Tomografía computada de tórax
Hallazgos: Examen técnicamente adecuado, con buena opacificación de la arteria pulmonar y sus ramas. No se observan defectos de llene en el árbol arterial pulmonar compatibles con trombos. Tronco de la arteria pulmonar de 30 mm de diámetro. Leve cardiomegalia global , con relación VD/VI < 1. Grandes vasos mediastínicos con disposición normal. No se observan linfonodos mediastínicos aumentados de tamaño. Superficies pleurales y pericardio sin alteraciones. Árbol traqueo-bronquial principal permeable. Pulmones poco insuflados y con artefacto de movimiento, lo que deteriora la calidad del examen. No se observa condensación.
Impresión diagnóstica: Examen sin evidencias de tromboembolismo pulmonar. Cardiomegalia.